Hallazgos: Adecuado contraste de la arteria pulmonar y sus ramas, no se identifica defectos de llenado que sugieran trombos. Tronco arterial pulmonar dilatado, mide 31 mm. Engrosamiento y calcificación de los velos de la válvula pulmonar. Válvulas protésicas aórtica, mitral y tricuspídea. Extensa calcificación del anillo mitral, que se extiende a las paredes del VI subvalvulares mitral y a los músculos papilares. No se observa derrame pericárdico. En el tercio basal del ventrículo izquierdo se observa una saliente de perfil sacular de aproximadamente 47 x 29 mm con pared calcificada, que está ubicada hacia posterior y superior del plano de la válvula mitral, contactando el tronco de la arteria pulmonar, que se llena con medio de contraste de forma similar que las cavidades izquierdas y que estaba presente en examen previo. No se observa colecciones paravalvulares tricuspídea es ni mediastínicas. Ectasia de arterias coronarias, con algunas calcificaciones parietales. Calcificaciones parietales aórticas. Aorta torácica de calibre normal. Derrame pleural derecho moderado, con densidad de agua y sin signos de loculación y derrame pleural izquierdo leve. Numerosas adenopatías mediastínicas, especialmente prevasculares, dispuestas en conglomerado. También se observa adenopatías axilares y retropectorales izquierdas, todas ellas presentes en estudio previo aunque de mayor tamaño. Atelectasia de gran parte del lóbulo inferior derecho. Vía aérea principal permeable. Secreciones traqueales. Extensos focos de condensación y vidrio esmerilado que comprometen gran parte del lóbulo superior izquierdo y en los segmentos basales del lóbulo inferior izquierdo. Otros pequeños focos de relleno alveolar peribroncovasculares en el lóbulo superior derecho. Trazas de enfisema centroacinar. Alambres esternotomía continuos. Electrodos epicárdicos. Sin lesiones óseas de carácter agresivo. Acentuada incurvación escoliótica de columna dorsolumbar de convexidad izquierda. Aumento difuso de tamaño de la glándula tiroides, con algunos nódulos bilaterales. Adenopatías retroperitoneales. Hepatoesplenomegalia.
Impresión: Sin evidencias de tromboembolismo pulmonar. Neumonía multifocal, de predominio izquierdo, puede ser de origen infeccioso o hemorrágico. Derrame pleural bilateral mayor a derecha. Dilatación de la arteria pulmonar y signos de valvulopatía pulmonar. Adenopatías mediastínicas, retroperitoneales y axilares izquierdas. Seudoaneurisma del VI antiguo paravalvular mitral. Bocio nodular. Ateromatosis aortocoronaria.